Hallazgos:
Vía aérea principal permeable. No se observa focos de condensación ni nódulos pulmonares sospechosos. No se identifica derrame pleural. Superficies pleurales lisas. Grandes vasos mediastínicos permeables y de calibre normal con algunas placas de ateroma en el origen de los troncos supraaórticos y la pared aórtica. Corazón de tamaño normal. Calcificaciones en arterias coronarias. No se observa derrame pericárdico. Linfonodos mediastínicos de tamaño normal. No se observa adenopatías hiliares. Esqueleto torácico sin lesiones destructivas.

Impresión:
Ateromatosis aortocoronaria.